Hallazgos: Vía aérea principal permeable, con secreciones laminares en tráquea y bronquio principal izquierdo. Enfisema pulmonar paraseptal y centrolobulillar moderado a severo. No se observan focos de condensación. No se identifica nódulos mayores a 6 mm. Bronquiectasias por tracción bilaterales. Aumento difuso de la densidad del parénquima pulmonar en vidrio esmerilado No se observa derrame pleural ni pericárdico. Tronco de la arteria pulmonar mide 27 mm. Ventriculo izquierdo de tamaño aumentado, de similar magnitud que en estudio previo. Linfonodos mediastínicos prevasculares, subcarinales y paratraqueales inferiores bilaterales aumentados de tamaño, formando conglomerados de hasta 19 mm. Esqueleto torácico sin lesiones traumáticas ni destructivas. Colelitiasis .
Impresión: Enfisema y fibrosis pulmonar con patrón tipo UIP. Aumenot de la densidad del parénquima pulmonar que puede reprensentar congestión Aumento de tamaño de cavidades cardiacas Adenopatías mediastínicas de mayor tamaño. Colelitiasis